Descripción de hallazgos:
Tráquea y bronquios de calibre normal, permeables, con algunas secreciones en la tráquea superior. Nódulo con densidad de partes blandas subpleural de 6 mm en segmento basal lateral del lóbulo inferior derecho sin cambios respecto a tomografía de abdomen de mayo de 2018. Otros pequeños nódulos sólidos bilaterales de 2 mm. Dos nódulos calcificados de 2 mm en segmento lateral del lóbulo medio, benignos. No se visualiza áreas de condensación. Superficies pleurales lisas. Corazón de tamaño normal. Arteria pulmonar de calibre conservado. Aorta de calibre y trayecto normales. No se identifica adenopatías mediastínicas ni axilares. No hay lesiones óseas destructivas. Discretos cambios degenerativos de la columna dorsal. Hemangioma en cuerpo vertebral de T2. Pequeña hernia diafragmática posterior izquierda con contenido adiposo.

Impresión diagnóstica:
Pequeños nódulos pulmonares bilaterales de naturaleza indeterminada.